Hallazgos: Árbol traqueo-bronquial principal permeable. Mínimo enfisema paraseptal apical. Pulmones adecuadamente insuflados, sin imágenes de condensación. Nódulos sólidos de 4 mm y 3 mm en el segmento anterior del LSD (imagen 43 y 52) y otros dos subpleurales de 3 mm en el segmento lateral del LM. Nódulo basal posterior derecho de 3 mm (imagen 95). Otro nódulo sólido en segmento basal lateral del LII de 3 mm (imagen 91). Nódulo subsólido de 4 mm en el segmento apicoposterior del LSI (imagen 61). Superficies pleurales y pericardio sin alteraciones. Corazón de tamaño normal. Grandes vasos mediastínicos de trayecto y calibre normales. El tronco de la arteria pulmonar mide 26 mm. Dilatación de la aorta ascendente, mide 41 mm, con algunas placas ateromatosas en aorta descendente. No se observan linfonodos mediastínicos ni hiliares aumentados de tamaño. Cambios degenerativos en columna dorsal, sin lesiones destructivas.
Impresión: Nódulos pulmonares bilaterales, sin cambios respecto a examen previo. Leve dilatación de la aorta ascendente. Resto sin cambios significativos que consignar.